Hallazgos: Adecuada opacificación de la arteria pulmonar y sus ramas principales, no identificando defectos de llene sugerentes de tromboembolismo pulmonar. Corazón de tamaño normal, sin signos de sobrecarga ventricular derecha. Tronco de la arteria pulmonar mide 24 mm a nivel de la bifurcación. Aorta torácica de calibre normal en todos sus segmentos, sin alteraciones parietales significativas. Troncos supraaórticos permeables y de configuración habitual. Como variante anatómica la arteria vertebral izquierda nace desde el arco aórtico. Pericardio fino, sin derrame. No se observa derrame pleural. Vía aérea central principal permeable. No se aprecian focos de condensación. Opacidades en vidrio esmerilado, algunas bandas parenquimatosas y densidades lineales paralelas a la superficie pleural, hacia el aspecto posterior de ambos lóbulos inferiores y mayores a derecha. Se asocia diminución de volumen pulmonar. Dos pequeños focos de vidrio esmerilado, uno peribronquial en lóbulo superior derecho y otro en la periferia del lóbulo superior izquierdo. El área comprometida no supera el 25% del parénquima pulmonar. No se aprecian adenopatías en mediastino. Esqueleto torácico sin lesiones de aspecto agresivo. Cálculos calcificados en la vesícula biliar.
Impresión diagnóstica: Estudio sin signos de tromboembolismo pulmonar. Opacidades en vidrio esmerilado y bandas parenquimatosas de predominio posterior y basal, que dado antecedentes son acordes a la evolución esperable de neumonía covid 19.